Descripción de hallazgos:
Se obtiene buena opacificación de la arteria pulmonar y sus ramas, no identificando defectos de llene en el árbol arterial pulmonar compatibles con trombos. Tronco de la arteria pulmonar de 24 mm. Corazón de tamaño global conservado, con leve dilatación de cavidades derechas. Calcificaciones en arterias coronarias. Grandes vasos mediastínicos permeables y de calibre normal. Pericardio sin alteraciones. No observo derrame pleural significativo. Adenopatías hiliares y retrocrurales derechas de hasta 12 mm y linfonodos subcarinales, sin cambios. Vía aérea principal permeable. Persiste el extenso patrón micronodular centrolobulillar bilateral de predominio superior, con algunos pequeños focos de opacidad en vidrio esmerilado periféricos en ambos lóbulos superiores. Atelectasia basal periférica del lóbulo inferior izquierdo, sin cambios. Resto del estudio sin nuevos hallazgos.

Impresión:
Estudio sin evidencia de tromboembolismo pulmonar. Persiste el patrón micronodular bilateral, algunos focos en vidrio esmerilado en lóbulos superiores, de aspecto infeccioso inflamatorio. Pequeñas adenopatías hiliar derecha y mediastínicas, sin cambios.